TC de tórax
Descripción de hallazgos: Examen limitado parcialmente por movimiento e hipoinsuflación. Árbol traqueo-bronquial principal permeable. Escasas secreciones traqueales. Pequeños traqueoceles en el aspecto posterolateral derecho de la tráquea. No identifico imágenes de condensación ni nódulos mayores de 5 mm. Nódulo calcificado en segmento superior del lóbulo inferior derecho, benigno. Tenues opacidades en vidrio esmerilado en las regiones posteriores de ambos lóbulos inferiores, posiblemente por fenómenos hipoventilatorios. Grandes vasos mediastínicos de calibre y trayecto conservados. Placas ateromatosas hipodensas, con algunas calcificaciones en aorta y en vasos supraaórticos. Corazón de tamaño normal. Extensas calcificaciones en vasos coronarios. No se identifican linfonodos mediastínicos aumentado de tamaño. Esqueleto torácico sin lesiones de aspecto infiltrativo ni destructiva evidente.
Impresión: Ateromatosis aortocoronaria y de vasos supraaórticos.